Hallazgos: Vía aérea principal permeable. No se observa focos de condensación ni nódulos de carácter sospechoso. Atelectasias hipoventilatorias en los segmentos posteriores. Pequeño quiste aéreo de pared fina en el lóbulo inferior derecho, inespecífico. No se observa derrame pleural. Aumento difuso de tamaño de la glándula tiroides. Grandes vasos mediastínicos permeables y de calibre conservado. Corazón de tamaño normal. No se observan adenopatías. Várices periesofágicas. Fracturas costales anteriores derechas no desplazadas, sin cambios respecto estudio previo. Fractura del arco anterior de la quinta costilla izquierda con cambios reparativos. Imagen sugerente de fractura no desplazada del arco anterior de la cuarta costilla izquierda.
Impresión: Bocio difuso. Várices periesofágicas. Fracturas costales anteriores derechas, sin cambios respecto a estudio previo. Fractura del arco anterior de la quinta costilla izquierda con cambios reparativos. Imagen sugerente de fractura no desplazada del arco anterior de la cuarta costilla izquierda.